Informe de TC de tórax

Hallazgos:
Árbol traqueo-bronquial principal permeable. Ocupación por contenido hipodenso de bronquio subsegmentario basal posterior izquierdo, sin cambios. Pulmones sin imágenes de condensación. Los pequeños nódulos pulmonares visibles en examen previo, no han variado en tamaño ni en número. No observo nuevos nódulos. Superficies pleurales y pericardio sin alteraciones. Corazón de tamaño normal. Vasos mediastínicos de trayecto y calibre normales. Calcificaciones en aorta. No se observa linfonodos aumentados de tamaño. Linfonodo hiliar derecho de 9 mm. Esqueleto torácico sin lesiones traumáticas ni infiltrativas evidentes.

Impresión diagnóstica:
Pequeños nódulos pulmonares de naturaleza indeterminada, sin cambios. Ateromatosis aórtica.